Informe de TC de tórax

Hallazgos:
Vía aérea principal permeable, con algunas secreciones en la tráquea y bronquio fuente izquierdo. Leve dilatación bronquial cilíndrica en los lóbulos inferiores y lóbulo medio. No se observa focos de condensación ni nódulos de carácter sospechoso. Bandas atelectásicas bibasales. No se observa derrame pleural. Grandes vasos mediastínicos de calibre conservado. Corazón de tamaño normal. No se observaron adenopatías ni lesiones óseas de carácter agresivo. Aumento de tamaño de la glándula tiroides.

Impresión:
Bronquiectasias bilaterales. Bocio difuso.